TC de tórax

Hallazgos:
Árbol traqueo bronquial principal permeable. Opacidades reticulares periféricas de predominio basal y posterior, mayor en lóbulo inferior derecho, que se asocian a bronquielectasias por tracción, que no han variado respecto a estudio previo. No se observa panal. No se observa nódulos ni focos de condensación. Superficies pleurales y pericardio sin alteraciones. Corazón de tamaño normal Grandes vasos mediastínicos de calibre y trayecto conservado. Placas calcificadas en aorta y vasos coronarios. No se observa linfonodos aumentados de tamaño. Nódulos tiroideos hipodensos, el mayor de ellos de 8 mm en lóbulo derecho, sin cambios. Sin lesiones óseas de aspecto infiltrativo en esqueleto torácico. Cambios degenerativos en columna dorsal.

Impresión diagnóstica:
Estudio sin evidencias de diseminación en el tórax. Cambios fibróticos pulmonares leves, sin cambios. Ateromatosis aortocoronaria. Nódulos tiroideos sin cambios.